Informe de TC de tórax
Hallazgos: Se observa adecuada opacificación de la arteria pulmonar, la cual es de calibre normal. No se observan defectos de llene sugerentes de tromboembolismo pulmonar hasta el nivel segmentario. Los vasos mediastínicos de configuración habitual. Árbol tráqueo bronquial permeable. Existen cambios posquirúrgicos a nivel del mediastino, por una gastrectomía parcial con ascenso gástrico. Existe un tubo de drenaje ingresando por el hemitórax derecho, que se dirige por el plano cisural hacia la región media posterior. Existen signos de leve neumomediastino y neumotórax. Pulmones hipoinsuflados, fenómenos hipoventilatorios en la región basal posterior derecha. No se observa nódulos pulmonares. Derrame pleural bilateral mayor a izquierda, asociado a una condensación atelectásica de este mismo lado y algunas bandas atelectásicas basales a derecha. Extenso enfisema subcutáneo de la pared torácica, especialmente hacia anterior con extensión lateral y dorsal. Corazón de tamaño en límite superior, sin signos de derrame pericárdico. Mínima cantidad de aire en el canal raquídeo.
Impresión diagnóstica: Examen sin evidencias de trombo embolismo pulmonar actual. Leve neumomediastino y neumotórax. Derrame pleural bilateral, mayor a izquierda, asociado a condensación atelectásica de este mismo lado, y algunas bandas atelectásicas a derecha. Extenso enfisema de la pared toráxico según lo descrito.